Informe de TC de tórax

Hallazgos:
Examen técnicamente adecuado, con adecuada opacificación de la arteria pulmonar y ramas principales. Se observan defectos de llene endoluminales centrales en las ramas de la arteria pulmonar para el lóbulo inferior derecho, língula y lóbulo inferior izquierdo, compatibles con trombos de aspecto agudo. El tronco de la arteria pulmonar, aumentado de calibre, mide 30 mm, sin cambios significativos respecto a estudio previo. Aorta ascendente de calibre aumentado, mide 45 mm de diámetro mayor. Cámaras cardiacas de tamaño conservado, con una relación ventrículo derecho, ventrículo izquierdo mayor a 1. Restantes grandes vasos mediastínicos de trayecto y calibre conservado. Elongación de la aorta torácica descendente. No se observan linfonodos mediastínicos aumentados de tamaño. Se observan algunas placas pleurales calcificadas en cavidad pleural derecha, inespecíficas. Árbol traqueo bronquial principal permeable, con escasas secreciones a nivel del tercio medio de la tráquea. Atenuación en mosaico, con menor calibre de los vasos en las áreas de menor atenuación, en este estudio sin fase espirativa, las cuales se ubican a nivel del lóbulo superior derecho y ambos lóbulos inferiores. Esqueleto torácico sin lesiones traumáticas ni destructivas. Calcificación esplénica, de naturaleza indeterminada.

Impresión:
Compatible con tromboembolismo pulmonar agudo en ramas para ambos lóbulos inferiores y língula, asociado a signos de sobrecarga de cavidades derechas. Dilatación del tronco de la arteria pulmonar y atenuación en mosaico que puede estar en el contexto de hipertensión pulmonar. Dilatación aneurismática de la aorta ascendente. Ateromatosis aorto coronaria y de vasos supra aórticos.